Informe de TC de tórax

Descripción de hallazgos:
Vía aérea central permeable. Opacidades en vidrio esmerilado y reticulares de distribución bilateral, difusa, con gradiente ápico-basal, más bien homogéneas hacia las bases, asociadas a bronquiectasias y bronquiolectasias por tracción de predominio en ambas bases, con un claro respeto subpleural. No se observa panalización. Se identifica un foco de condensación que compromete los segmentos posterior y apical del lóbulo superior derecho. Pequeños nódulos pulmonares bilaterales, menores de 10mm, de naturaleza indeterminada. Superficies pleurales y pericardio sin alteraciones. Corazón de tamaño normal. Grandes vasos mediastínicos de trayecto y calibre normales. Tronco de la arteria pulmonar 28 mm de diámetro. Se identifica una dilatación esofágica, más evidente en su tercio distal. Adenopatias mediastinicas superiores de hasta 20 mm. Esqueleto torácico sin lesiones.

Impresión:
Foco de condensación del lóbulo superior derecho. Signos de enfermedad intersticial difusa, considerar NSIP, existen algunos elementos de fibrosis.. Se sugiere estudiar resuelto cuadro agudo. .